Informe de TC de tórax

Hallazgos:
Examen limitado por artefacto de movimiento. Árbol tráqueo-bronquial principal permeable. Pulmones poco insuflados. Opacidades focales en el segmento apicoposterior del lóbulo superior izquierdo y peribroncovasculares bilaterales de predominio basal compatibles con focos neumónicos en evolución. . Leve engrosamiento septal en lóbulos superiores. Leve derrame pleural derecho. Grandes vasos mediastínicos de trayecto y calibre normal. No se observa linfonodos mediastínicos aumentados de tamaño. Corazón aumentado de tamaño. Vía venosa central subclavia derecha, con extremo distal en aurícula derecha. Sonda enteral con extremo distal en estómago.

Impresión:
Focos de condensación bilaterales compatibles con neumonía. Derrame pleural derecho.